TC de tórax
Hallazgos: El origen de las arterias coronarias es normal, dominancia derecha. El score de calcio coronario es de 3520 UA (muy alto riesgo). Corazón aumentado de tamaño. No se observa derrame pericárdico. Dilatación de la aorta ascendente, alcanza 47 mm. Calcificaciones parietales aórticas. El tronco arteria pulmonar también está dilatado, mide 34 mm. Enfisema pulmonar paraseptal sustancial. Linfonodo paratraqueal inferior derecho levemente aumentado de tamaño, de 11 mm, inespecífico.